Hallazgos:
Aorta torácica con aumento de calibre aneurismático de la porción sinusal y aorta ascendente proximal de hasta 42 mm. Pequeña ateromatosis cálcica de la aorta descendente. Segmento Medida (mm) Anillo valvular aórtico 31 Porción sinusal 41 Unión sino-tubular 28 Aorta ascendente proximal 42 Aorta ascendente distal 30 Arco aórtico transverso 26 Arco aórtico distal 26 Istmo 24 Aorta descendente 24 Aorta infradiafragmática 17 Aorta a la altura del tronco celíaco 22 Aorta a la altura de la arteria mesentérica superior 20 Aorta a la altura de las arterias renales 18 Tronco de la arteria pulmonar normal, mide 24 mm de diámetro. Corazón de tamaño normal. Calcificación de la válvula aórtica (787 UH). Válvula aórtica morfológicamente tricuspíde. Linfonodos mediastínicos de tamaño normal. Superficies pleurales y pericardio sin alteraciones. Árbol traqueo-bronquial principal permeable. Pulmones adecuadamente insuflados, sin imágenes de condensación ni nódulos. Esqueleto torácico sin lesiones. Clips quirúrgicos de la vía biliar. Quistes parapiélicos derechos. Quiste simple cortical renal izquierdo.

Impresión diagnóstica:
Leve dilatación aneurismática de la aorta ascendente. Valvulopatía aórtica. Mínima ateromatosis aórta descendente.